Descripción de hallazgos: Árbol traqueo-bronquial principal permeable. Pulmones sin imágenes de condensación. Nódulo completamente calcificado de 9 mm en el segmento basal lateral del LII, benigno. No se observa otros nódulos. Superficies pleurales y pericardio sin alteraciones. Corazón de tamaño normal. Calcificaciones en arterias coronarias. Grandes vasos mediastínicos de trayecto y calibre normales. No se observa linfonodos mediastínicos aumentados de tamaño. Nódulos tiroideos izquierdos, el mayor de 20 mm. No se observa lesiones óseas traumáticas ni destructivas en el esqueleto torácico.
Impresión diagnóstica: Examen sin evidencias de diseminación torácica del primario conocido. Nódulos tiroideos izquierdos que se sugiere caracterizar con ecotomografía. Leve ateromatosis coronaria.